Informe de TC de tórax

Hallazgos:
Tráquea y bronquios principales permeables. El parénquima pulmonar no se identifican focos de condensación ni nódulos. No se identifica derrame pleural ni pericárdico, tampoco neumotórax. Corazón de tamaño conservado. Grandes vasos mediastínicos permeables y de calibre conservado. El tronco de la arteria pulmonar mide 25 mm. Reservorio de quimioterapia pectoral izquierda, con extremo distal del catéter localizado en vena cava superior. No se identifican adenopatías mediastínicas, hiliares, cervicales ni axilares. Remanente de tejido tímico, de menor tamaño en estudio anterior. Hemangioma en cuerpo vertebral de D9, resto de las estructuras óseas sin cambios.

Impresión:
Examen sin hallazgos de significado patológico.